Informe de TC de tórax
Hallazgos: Árbol traqueo-bronquial principal permeable. No se observan focos de condensación ni nódulos pulmonares de carácter sospechoso. Atelectasias subsegmentarias en la língula y lóbulo medio. Mínimo enfisema centrolobulillar del lóbulo inferior izquierdo. Superficies pleurales y pericárdica sin alteraciones. Corazón de tamaño normal. Grandes vasos mediastínicos de calibre y trayecto normales. No se observa linfonodos mediastínicos ni axilares aumentados de tamaño. Esqueleto torácico sin lesiones traumáticas ni infiltrativas evidentes.
Impresión diagnóstica: Mínimo enfisema pulmonar.